Tomografía computada de tórax
Hallazgos: Aorta torácica permeable, de calibre y trayecto conservados en todos sus segmentos, con placas de ateromas calcificadas parietales en el arco aórtico y en la aorta descendente. No se observa hematoma intramural, flap de disección ni cambios inflamatorios perivasculares. Orígenes de los troncos supraaórticos, tronco celíaco y arteria mesentérica superior permeables. Troncos supraaórticos elongados. Tronco de la arteria pulmonar de 17 mm de diámetro, sin trombos en sus ramas principales. Corazón de tamaño normal, con leve crecimiento de la aurícula izquierda. Extensas calcificaciones en la válvula mitral. Linfonodos mediastínicos de tamaño normal, Superficies pleurales y pericardio sin alteraciones. Árbol traqueo-bronquial principal permeable. No se observa focos de condensación ni nódulos pulmonares de carácter sospechoso. Opacidades reticulares periféricas y algunas bronquiolectasias por tracción predominantemente hacia las bases. No se observa panal. Esqueleto torácico sin lesiones traumáticas ni infiltrativas evidentes. Nódulo bien delimitado con densidad de tejido adiposo en el músculo subescapular izquierdo, posiblemente lipoma. Cálculo de 23 mm calcificado en la vesícula biliar. Quiste cortical renal izquierdo de 11 mm.
Impresión: Ateromatosis aórtica. Dilatación de la aurícula izquierda, con signos de valvulopatía mitral. Enfermedad pulmonar difusa con elementos de fibrosis, con patrón de probable UIP. Colecistolitiasis.